INFORME DE TC DE TÓRAX
HALLAZGOS: La aorta torácica es de calibre normal, mide 3,5 cm la aorta ascendente, 2,7 el arco aórtico y 2,4 la aorta descendente. Se encontró calcificación severa del plano valvular aórtico, algunas calcificaciones de su anillo valvular, no se observa calcificaciones en la aorta ascendente. El arco aórtico muestra calcificación severa. La aorta descendente muestra calcificación leve. No se demuestra dilataciones focalizadas aórticas. Arteria pulmonar levemente aumentada de calibre, alcanzando 3,4 cm a nivel del tronco. Calcificaciones de las arterias coronarias. Corazón de tamaño normal. No observo alteraciones en el pericardio. No observo derrame pleural. El árbol traqueo bronquial principal permeable. En el segmento lingular superior se encontró un nódulo no calcificado pulmonar de 5 mm. Opacidad nodular sub-pleural en el segmento basal lateral del lóbulo derecho, de 4 mm. Pequeño nódulo de 3 mm basal lateral en lóbulo inferior izquierdo. No se observa derrame pleural, ni pericárdico.
IMPRESIÓN: Esclerosis valvular aórtica. Calcificación severa del arco aórtico. Signos de hipertensión pulmonar. Pequeños nódulos pulmonares de naturaleza indeterminada.